TOMOGRAFÍA COMPUTADA DE TÓRAX

DESCRIPCIÓN DE HALLAZGOS:
Examen técnicamente adecuado, con buena opacificación de la arteria pulmonar y sus ramas. No se observan defectos de llene en el árbol arterial pulmonar compatibles con trombos. Tronco de la arteria pulmonar de 26 mm de diámetro, en rango normal. Cámaras cardiacas de tamaño conservado, con relación VD/VI < 1. Derrame pericárdico laminar. Ateromatosis coronaria. Grandes vasos mediastínicos sin alteraciones. Cateter yugular derecho con extremo distal en VCS. No se observan linfonodos mediastínicos aumentados de tamaño. Superficies pleurales sin alteraciones. Árbol traqueo-bronquial principal permeable. Leve engrosamiento bronquial difuso. Tenues opacidades en vidrio esmerilado de distribución periférica, más evidentes en LSI. Nódulo pulmonar sólido de 5 mm en el segmento anterior del lóbulo superior derecho (imagen 157). Bandas atelectásicas en ambas bases pulmonares. Esqueleto torácico sin lesiones. Signos de daño hepático crónico, esplenomegalia, ascitis moderada, colelitiasis.

IMPRESIÓN DIAGNÓSTICA:
Examen sin evidencias de tromboembolia pulmonar. Tenues focos de vidrio esmerilado que pueden estar en contexto de neumonía por COVID 19. Nódulo pulmonar derecho, inespecífico. Daño hepático crónico con signos de hipertensión portal.